Informe de TC de tórax

Descripción de hallazgos:
Árbol tráqueo-bronquial principal permeable. Grandes vasos mediastínicos de trayecto y calibre normal. No se identifican imágenes de condensación. Nódulo pulmonar sólido, redondeado, que mide 4 mm y se ubica en la periferia del segmento lingular superior del LSI (imagen 233) No se observa derrame pleural ni pericárdico. Finas opacidades lineales periféricas en ambos lóbulos inferiores, probablemente por decúbito. No se identifican adenopatías mediastínicas Corazón de tamaño normal. Fractura de rasgo oblicuo levemente desplazada en el manubrio esternal, lateralizada a derecha.

Impresión:
Fractura del manubrio esternal. Pequeño nódulo pulmonar izquierdo inespecífico.